HALLAZGOS: Árbol traqueo-bronquial principal permeable. Se identifican al menos dos opacidades nodulares, con uno de mayor tamaño de 20 mm en el segmento basal posterior del lóbulo inferior derecho (imagen 200), de contornos irregulares, con pequeña cavitación central y que se margina parcialmente por vidrio esmerilado. El segundo nódulo de 9 mm se localiza en el lóbulo izquierdo (imagen 146) y presenta contornos mal definidos. La opacidad nodular subplural del lóbulo superior izquierdo de 14mm (imagen 133), presenta morfología aplanada e impresiona de aspecto atelectásico. Pequeño nódulo sólido parcialmente calcificado de 5 mm en segmento anterior del lóbulo superior derecho (imagen 97). Grandes vasos mediastínicos de calibre y trayecto conservados. Superficies pleurales y pericardio sin alteraciones. Corazón de tamaño normal. No se identifican linfonodos mediastínicos ni hiliares mayores de 10 mm. Esqueleto torácico sin lesiones de aspecto destructivo o infiltrativo evidentes.
IMPRESIÓN: Nódulos pulmonares bilaterales, con uno de mayor tamaño en el lóbulo inferior derecho de aspecto inflamatorio. Dentro de las posibilidades considerar infección versus vasculitis, parece poco probable una lesión neoplásica. Se sugiere controlar.